TC de tórax

Hallazgos:
Árbol traqueo-bronquial principal permeable. No se observan imágenes de condensación ni nódulos sospechosos. Superficies pleurales y pericardio sin alteraciones. Corazón de tamaño normal. Grandes vasos mediastínicos de trayecto y calibre normales. Ateromatosis cálcica en aorta y en vasos supraaórticos. Adenopatía paratraqueal inferior izquierda mide 11 mm en el eje menor en este control. Esqueleto torácico sin lesiones traumáticas ni infiltrativas evidentes. Reservorio de quimioterapia en región pectoral derecha con extremo distal en vena cava superior.

Impresión:
Adenopatía paratraqueal inferior izquierda de leve mayor tamaño.